Informe de TC de tórax
Hallazgos: Nódulo del segmento lingular superior de 2,4 cm (medía 1.9 cm.). Nódulo del segmento basal lateral del lóbulo inferior izquierdo de 2 x 1,7 cm (medía 1,8 x 1,2 cm). Nódulo del segmento basal lateral del lóbulo inferior izquierdo de 1.6 cm. (no presenta cambios significativos). Nódulo del segmento basal medial del lóbulo inferior derecho de 1,6 cm (medía 1,2 cm). Nódulo del segmento basal anterior del lóbulo inferior derecho de 1,7 cm (media 1,5 mm. ). Nódulo del segmento lateral del lóbulo medio de 1,5 cm (medía 1,2 cm. ). Nódulo del segmento medial del lóbulo medio de 1,8 cm (medía 1,3 cm). Nódulo del segmento posterior del lóbulo superior derecho de 1,4 cm (medía 1,1 cm). Los restantes nódulos pulmonares menores de 1 cm. de diámetro también han experimentado crecimiento. No se observa aparición de nuevos nódulos. Una adenopatía mediastínica pre-vascular creció de 1.8 a 2 cm. de diámetro. El árbol tráqueo bronquial principal se observa permeable. Las estructuras vasculares mediastínicas no presentan alteraciones salvo algunas placas calcificadas en las paredes aórticas. Cámaras cardíacas de tamaño normal. No se observa derrame pleural. No se observa derrame pericárdico. Catéter de quimioterapia con su extremo distal insinuándose en aurícula derecha.
Impresión: Control de metáfisis pulmonares con crecimiento respecto a control previo.